INFORME DE TC DE TÓRAX
HALLAZGOS: Examen limitado técnicamente adecuado, por artefacto de movimiento. No se observan defectos de llene en el árbol arterial pulmonar compatibles con trombos. Tronco de la arteria pulmonar de 29 mm de diámetro. Severa cardiomegalia, con dilatación de la s 4 cámaras. Se observan múltiples placas de ateroma calcificadas en la aorta torácica, llama la atención a nivel de la pared lateral izquierda, se observa un trombo mural de 18 x 8 mm. Dilatación del cayado de la vena ázigos. No se observan linfonodos mediastínicos aumentados de tamaño. Superficies pleurales y pericardio sin alteraciones. Árbol traqueo-bronquial principal permeable. Pulmones regularmente insuflados, con algunas áreas en vidrio esmerilado, en ambos pulmones. Esqueleto torácico sin lesiones.
IMPRESIÓN: Examen sin evidencias de tromboembolismo pulmonar. Severa cardiomegalia asociada a algunos signos de congestión pulmonar. Ateromatosis aórtica. Imagen compatible con trombo mural del cayado de la aorta..